TC de tórax
Hallazgos: Vía aérea central permeable, secreciones en el bronquio izquierdo. Enfisema pulmonar centrolobulillar. Persiste compromiso difuso parcheado pulmonar con migración de algunos focos, con aumento de las áreas en vidrio esmerilado, predominantemente en lóbulos superiores. Ha disminuido levemente el componente de relleno alveolar de las bases. Han aparecido nuevas imágenes de relleno alveolar en segmentos superiores de ambos lóbulos inferiores. Estas alteraciones se asocian a moderada dilatación bronquial. Persiste pequeño nódulo adosado en LSD. No se observa derrame pleural. Se logra adecuado contraste a nivel de arteria pulmonar y sus ramas, sin imágenes endoluminales sugerentes de trombos. Aorta y arteria pulmonar son de trayecto y calibre normales. Destaca la presencia de contenido hipodenso, de bordes irregulares, en aorta ascendente y arco sugerente de trombo. Corazón de tamaño normal, con relación VD/VI menor a 1. Superficie pericárdica sin alteraciones. Algunos linfonodos mediastínicos prevasculares, paratraqueales , subcarinales e hiliares aumentados levemente de tamaño.
Impresión: Focos de relleno alveolar parcheados que han migrado respecto a examen previo, con aumento del componente en vidrio esmerilado en los lóbulos superiores que puede corresponder a la evolución de una neumonia organizada. Trombo en aorta ascendente y arco aórtico. Resto de examen sin cambios significativos.